TC de tórax

Descripción de hallazgos:
Árbol traqueo-bronquial principal permeable, con algunas impactaciones bronquiolares distales. Pulmones adecuadamente insuflados, sin imágenes de condensación. Tenues densidades centrolobulillares micronodulares en vidrio esmerilado periféricas en los lóbulos superiores. Nódulo poligonal subpleural de 7 mm en el segmento basal anteromedial (imagen 221), sin cambios, posiblemente linfonodo intrapulmonar. No se observa nódulos de morfología sospechosa. No se observan áreas de atrapamiento aéreo en fase espirativa. No se identifica derrame pleural ni neumotórax. Corazón de tamaño normal, sin derrame pericárdico. Grandes vasos mediastínicos de trayecto y calibre normales. No se observan linfonodos mediastínicos ni axilares aumentados de tamaño. Esqueleto torácico sin lesiones infiltrativas. Artrodesis dorsolumbar, con barras de fijación y tornillos transpediculares.

Impresión diagnóstica:
Signos de bronquiolitis respiratoria.